INFORME DE TC DE TÓRAX

DESCRIPCIÓN DE HALLAZGOS:
Vía aérea principal permeable. Opacidades en vidrio esmerilado peribroncovascular bilaterales de franco predominio central a derecha, y escasas imágenes basales izquierdas. No se observa derrame pleural. Ocupación parcial del bronqujo del lóbulo medio y su segmento medial aparentemente por contenido líquido ¿sangre? . No se observa una lesión expansiva Superficies pleurales y pericárdica sin alteraciones. Corazón de tamaño normal. Grandes vasos mediastínicos de trayecto normal. El tronco de la arteria pulmonar esta levemente dilatado, mide 33 mm. La aorta ascendente mide 42 mm. No se observan linfonodos mediastínicos aumentados de tamaño. Esqueleto torácico sin lesiones destructivas. Catéter venoso derecho con su extremo distal a nivel de vena cava superior. Aumento difuso de glándula tiroidea, de predominio de lóbulo izquierdo.

IMPRESIÓN:
Opacidades en vidrio esmerilado de predominio derecho, concordantes con la sospecha hemorragia alveolar. Ocupación aparentemente por sangre del bronquio del lóbulo medio. Aumento de calibre de la arteria pulmonar. Leve aumento de calibre de la aorta ascendente. Bocio tiroideo.